Hallazgos: Árbol tráqueo-bronquial principal permeable. Tubo endotraqueal a 29 mm de la carina. Grandes vasos mediastínicos de trayecto y calibre normal. Calcificaciones parietales de la aorta, troncos supraaórticos y coronarias. En ambas bases se observa la presencia de condensaciones atelectásicas, mayor a izquierda. Atelectasia completa del LSI con bronquiectasias quísticas y varicosas en su espesor. Bronquiectasia en el segmento superior del lóbulo inferior izquierdo. Derrame pleural moderado a izquierda. En el LSD se observan algunas quistes de aspecto enfisematoso. Nódulo ubicado en el segmento lateral del LM, de 2.5 mm. No se observa linfonodos mediastínicos aumentados de tamaño. Fracturas costales bilaterales antiguas. Corazón de tamaño normal. Con moderado derrame pericárdico. Sonda enteral con extremo distal en el estomago.
Impresión: Condensaciones atelectásicas bibasales, mayor a izquierda Derrame pleural moderado a izquierda. Atelectasia completa y bronquiectasias en el lóbulo superior izquierdo. Quistes enfisematosos derechos. Nódulo derecho, de naturaleza indeterminada. Derrame pericárdico. Ateromatosis calcica de la aorta, troncos supraaórticos y coronarias.